TC de tórax

Hallazgos:
Vía aérea principal permeable. Secreciones mucosas en la tráquea e impactaciones mucosas bronquiales periféricas en ambas bases. Engrosamiento bronquial bilateral, mayor en lóbulos inferiores. Nódulo sólido pericisural de 7 mm ubicado en el segmento medial del lóbulo medio (imagen 154). No se identifica imágenes de condensación categóricas. Atelectasias subsegmentarias en ambos lóbulos inferiores y en língula. Quistes aéreos aislados en campo lumbar derecho, pudieran ser de origen enfisematoso. Derrame pleural laminar bilateral. Grandes vasos mediastínicos de calibre y trayecto conservados. Catéter yugular derecho, con extremo distal en vena cava superior. Marcapasos en región pectoral izquierda con electrodo con extremo distal en VD. Ateromatosis calcificada aórtica y de vasos supraaórticos. Corazón aumentado de tamaño, con dilatación de ambas aurículas. Calcificaciones en vasos coronarios. No se identifica derrame pericárdico. Fracturas antiguas del sexto y séptimo arcos costales derechos. Lesiones osteolíticas de hasta 10 mm en la escápula derecha, marginadas por esclerosis y que algunas impresionan a interrumpir la superficie cortical.

Impresión:
Algunos signos inflamatorios de la vía aérea. Nódulo pulmonar derecho, de carácter inespecífico. Derrame pleural laminar bilateral. Cardiomegalia. Ateromatosis aórtica y de vasos coronarios. Lesiones escleróticas en escápula derecha, de naturaleza indeterminada. Considerar estudio dirigido.